Informe de TC de tórax

Hallazgos:
Árbol traqueo- bronquial principal permeable. Engrosamiento pleural basal izquierdo, asociado a derrame pleural leve, de menor cuantía, con presencia de clips metálicos. Persiste opacidad pulmonar focal peribronquial de 15 mm en el segmento posterior del lóbulo superior derecho (imagen 116), sin cambios. Pequeños nódulos pulmonares en el segmento anterior del lóbulo superior derecho (imagen 131) y en el segmento anterior de lóbulo superior izquierdo (imagen 66) sin cambios. No han aparecido nuevos nódulos. Opacidad pleuropulmonar periférica en segmento lingular inferior, de similar tamaño, con disminución de su contenido aéreo. Atelectasias subsegmentarias del lóbulo inferior izquierdo y medio. Grandes vasos mediastínicos de calibre y trayecto normal. Placas de ateroma hipodensas en aorta descendente. Corazón de tamaño normal. No se observa derrame pericárdico. Calcificaciones coronarias. No se observa linfonodos mediastínicos aumentados de tamaño. Linfonodos periesofágicos de hasta 6 mm. Puente óseo entre sexto y séptico arcos costales izquierdos en sus segmentos posteriores. Reservorio subcutáneo derecho, con catéter central derecho con extremo distal insinuado en aurícula derecha.

Impresión:
Engrosamiento focal pleural basal izquierdo, asociado a derrame pleural ipsilateral, de leve menor cuantía que en estudio previo. Pequeños nódulos y opacidades focales pulmonar bilaterales sin cambios significativos. Ateromatosis aortocoronaria. Resto sin variaciones significativas.